Hallazgos:
Examen técnicamente adecuado, con buena opacificación de la arteria pulmonar y sus ramas. No se observan defectos de llene en el árbol arterial pulmonar compatibles con trombos. Tronco de la arteria pulmonar de 36 mm de diámetro. Cámaras cardiacas de tamaño conservado, con relación VD/VI < 1. Calcificaciones parietales en arterias coronarias. Grandes vasos mediastínicos sin alteraciones. Ateromatosis cálcica en aorta torácica. Múltiples adenopatías paratraqueales, subaórticas y retrocrurales presentes en exámenes previos, las cuales han aumentado levemente de tamaño. Colección en el plano pleural adyacente al LI derecho, de paredes definidas, sin cambios. Masa pulmonar derecha con densidad de partes blandas que comprime el bronquio para el LSD y al bronquio intermedio determinando atelectasia de gran parte del pulmón derecho, permaneciendo aireado principalmente el segmento apical del LSD y parte del lóbulo medio. Nódulos pulmonares bilaterales de hasta 10 mm. Prótesis esofágica aparentemente bien situada. Catéter de quimioterapia con su extremo distal en tronco venoso braquiocefálico izquierdo. No se observa derrame pleural Múltiples implantes secundarios hepáticos.

Impresión:
Examen sin evidencias de tromboembolismo pulmonar. Neoplasia pulmonar de mayor tamaño que estudio previo que determina atelectasia de gran parte del pulmón derecho. Nódulos pulmonares bilaterales de aspecto neoplásico. Colección pleural derecha sin cambios. Múltiples adenopatías mediastínicas, de mayor tamaño respecto a examen previo. Implantes secundarios hepáticos. Ateromatosis aórtica.